INFORME DE TC DE TÓRAX

HALLAZGOS:
Se obtiene contraste adecuado de la arteria pulmonar y sus ramas. No se observa defectos de llene sugerentes de trombo. Tronco de la arteria pulmonar de calibre normal. Árbol tráqueo-bronquial principal permeable. Grandes vasos mediastínicos de trayecto y calibre normales. Bandas atelectásicas en ambos campos pulmonares. Discreta disminución de tamaño de un foco de condensación periferico del lobulo medio. El de la lingula no presenta variaciones Nódulo de 8 mm de diámetro en el segmento basal posterior del lobulo inferior izquierdo, sin cambios significativos. No se observa linfonodos mediastínicos aumentados de tamaño. Corazón de tamaño normal. Nodulos de 12 y 15 mm en la mama derecha.

IMPRESIÓN DIAGNÓSTICA:
Pequeños focos de condensación bilaterales periféricos, con resolucion parcial de uno de ellos. Examen negativo para tromboembolismo pulmonar. Nódulo pulmonar del lóbulo inferior izquierdo de naturaleza indeterminada.